TC de tórax

Hallazgos:
Árbol traqueo bronquial principal permeable, con algunas secreciones bronquiales. Opacidades reticulares intralobulillares con disposición difusa, sin un claro gradiente apicobasal pulmonar, lo que se acompaña de algunas opacidades en vidrio esmerilado y focos lobulillares de atrapamiento aéreo. No hay panalizacion. Al comparar con estudio previo permanece estable. Nódulo de 3 mm en el segmento anterior del lóbulo superior derecho, sin cambios. No se observa linfonodos mediastínicos aumentados de tamaño. Corazón de tamaño normal. Pericardio sin alteraciones. Grandes vasos mediastínicos son de trayecto y calibre normales. Ateromatosis calcificada de aorta y sus ramas supraaórticas y coronarias. No se observa derrame pleural. Nódulo tiroideo derecho de 13 mm.

Impresión:
Enfermedad pulmonar difusa de patrón inconsistente con UIP, sugerente de neumonitis por hipersensibilidad en etapa crónica. No presenta cambios significativos respecto a estudio previo. Nódulo pulmonar indeterminado, estable. Ateromatosis calcificada aortocoronaria. Nódulo tiroideo derecho, que se sugiere estudiar en forma dirigida con ecografía.